HALLAZGOS:
Árbol tráqueo-bronquial principal permeable. Grandes vasos mediastínicos de trayecto y calibre normal. Engrosamiento pleural por depósitos densos debido a su pleurodesis previa, lo que lleva importante disminución de volumen pulmonar izquierdo. Ha aumentado con respecto a examen previo engrosamiento septal, del intersticio y opacidades en vidrio esmerilado principalmente a izquierda. Se mantiene de igual tamaño nódulo de segmento lateral del LII y segmento anterior del LID, Ha aparecido nuevo nódulo de 6 mm en segmento superior del LII Leve a moderado derrame pleural a izquierda y escaso derrame pericardico. El compromiso del mediastino no ha variado. Corazón de tamaño normal. Múltiples nódulos mamarios a izquierda.

IMPRESIÓN:
Progresión de la imagines de Linfagitis Carcinomatosa.